TC de tórax

Hallazgos:
Árbol traqueo-bronquial principal permeable. Aparición de nódulos de 3 mm en el segmento apicoposterior del lóbulo superior izquierdo (imagen 95), de 5 mm en la língula (imagen 193) y de 2 mm en el segmento anterior del lóbulo superior derecho (imagen 108). Nódulo de 2 mm en segmento lateral del lóbulo medio (imagen 201), de 2 mm en segmento superior del lóbulo inferior izquierdo, descritos en examen anterior (162) y de 5 mm cisural derecho (imagen 179), sin cambios. Atelectasia subsegmentaria basal izquierda. No se identifica imágenes de condensación, derrame pleural ni neumotórax. Pericardio sin alteraciones. Dilatación de la aorta ascendente sin cambios significativos, con diámetro de 45 mm. Ateromatosis cálcica aórtica y de las arterias subclavias, con origen aberrante de arteria subclavia derecha, como variante anatómica. Trombosis crónica de la vena yugular derecha y la vena innominada, con desarrollo de colaterales. Corazón levemente aumentado de tamaño. Calcificaciones coronarias. No se observa linfonodos mediastínicos aumentados de tamaño. Pequeñas imágenes osteolíticas en arcos costales derechos, una de ellas fracturada en el quinto arco anterior. Reservorio subcutáneo en pared torácica superior derecha con extremo distal del catéter a nivel del tronco venoso braquiocefálico derecho. Pequeño nódulo hipodenso tiroideo derecho.

Impresión diagnóstica:
Aparición de pequeños nódulos pulmonares bilaterales según lo descrito. Resto de pequeños nódulos anteriormente descritos sin cambios. Dilatación de aorta ascendente. Pequeñas imágenes osteolíticas costales derechas, una de ellas fracturada, que pudieran ser de origen secundario. Resto del examen no presenta cambios significativos.